TC de tórax

Hallazgos:
Cambios postquirúrgicos del mediastino anterior, En situación retroesternal y en contacto con el saco pericárdico se identifica una colección con mayor atenuación ocupando el aspecto más anterior y lateral derecho, reflejando contenido hemático. Esta colección mide aproximadamente 64 x 37 x 68 mm y presenta burbujas aéreas en su espesor. Moderado derrame pericárdico, con realce de la serosa y densidad levemente aumentada, hasta 32 UH. Corazón de tamaño normal. Electrodos epicárdicos en VD. Reemplazo valvular aórtico y de un segmento de la aorta ascendente. No se observan flaps de disección ni hematomas parietales. Algunas placas ateromatosas calcificadas. Vasos supraaórticos permeables, con algunas placas ateromatosas mixtas. Árbol traqueo-bronquial principal permeable. No se observan focos de condensación. Leve derrame pleural bilateral, algo mayor que en estudio previo, asociado a atelectasias pasivas. En el segmento superior del lóbulo inferior izquierdo se observan algunos focos parcheados de atenuación en vidrio esmerilado. Adenopatías paratraqueal derecha y paraaórtica que miden hasta 11 mm en su eje menor. Alambres de esternotomía continuos. Separación de los cabos de la esternotomía en la región inferior donde alcanza hasta 5 mm, también con burbujas aéreas que se extienden hasta el plano cutáneo. Resto del estudio sin cambios significativos.

Impresión diagnóstica:
Hematoma retroesternal y signos de dehiscencia de esternotomía en la región inferior. Moderado derrame pericárdico. Leve derrame pleural bilateral. Reemplazo valvular aórtico y de aorta ascendente. Adenopatías mediastínicas, probablemente reactivas. Resto del examen sin cambios significativos.